Tomografía computada de tórax
Hallazgos: Tráquea permeable. Atelectasia cicatricial parcial del lóbulo superior derecho, principalmente extensas del segmento posterior. Persisten numerosas bronquiectasias quísticas y cilíndricas bilaterales, mayores en el lóbulo superior derecho, agrupadas en la región posterior. Fenómenos de impactación mucosa de la vía aérea periférica. No se observa focos de condensación. Patrón de atenuación en mosaico bilateral, con menor número de estructuras vasculares en las zonas de menor densidad. Nódulos calcificados en lóbulos superiores, sin cambios. Nódulo sólido de 9 mm en segmento basal anterior del lóbulo inferior derecho, de leve mayor tamaño que en examen previo. No se observa derrame pleural. Grandes vasos mediastínicos de trayecto y calibre conservados. Corazón de tamaño normal. Calcificaciones en arterias coronarias y en aorta descendente. Linfonodos mediastínicos de tamaño normal. Disminución difusa de la densidad hepática, compatible con esteatosis.
Impresión: Nódulo pulmonar basal derecho de leve mayor tamaño que en examen del año 2011 y que plantea el diagnóstico diferencial entre una lesión sólida e impactación mucosa en una bronquiectasia. Resto sin variaciones significativas.